Tomografía computada de tórax

Antecedentes:
Enfermedad pulmonar difusa y dolor torácico en estudio. Se dispone estudio previo TC de tórax del 19-10-17.

Hallazgos:
Árbol traqueobronquial principal. Algunas secreciones traqueales. No se observan focos de condensación ni nódulos pulmonares mayores de 5 mm. Pequeño nódulo sólido en segmento posterior del lóbulo superior derecho de 4 mm (imagen 119), inespecífico y sin cambios respecto a estudio previo. Granulomas calcificados derechos, benignos. En parénquima pulmonar se observa retículo bilateral de distribución subpleural y de predominio basal, asociado opacidades en esmerilado y bronquioloectasias por tracción de similar distribución. No se observa panalización. Comparativamente con estudio previo se observa discreto aumento de retículo hacia las bases. No se observa derrame pleural. Pericardio sin alteraciones. Cambios postquirúrgicos de cirugía de revascularización miocárdica. Extensas calcificaciones en vasos coronarios. Corazón de tamaño normal. Grandes vasos mediastínicos de tamaño y trayectos normales. Tronco de la arteria pulmonar 25 mm. Aorta torácica y vasos supraaórticos muestran numerosas placas parietales calcificadas. Adenopatía paratraqueal inferior izquierda de 12 mm. No identifico otros linfonodos mayores de 10 mm. Esqueleto torácico sin lesiones agresivas evidentes. Cálculos calcificados en porción declive de la vesícula y pequeña litiasis puntiforme renal derecha de 3 mm.

Impresión diagnóstica:
Signos de enfermedad pulmonar intersticial difusa, con patrón de probable UIP, con mínima progresión respecto a tomografía previa. Ateromatosis aorto coronaria y de vasos supraaórticos. Colecistolitiasis. Nefrolitiasis derecha.